Informe de TC de tórax

Descripción de hallazgos:
El árbol tráqueo bronquial principal se observa permeable. Lesiones cicatriciales en el lóbulo superior izquierdo. Se repite el patrón visible en tomografía computada previa, apreciándose pequeños focos de condensación y de atenuación en vidrio esmerilado migratorios, principalmente en las bases pulmonares, con desaparición de algunas focos y aparición de focos nuevos en otras zonas del parénquima pulmonar. No se observa derrame pleural.

Impresión:
Enfermedad pulmonar multifocal migratoria,. En los diagnósticos diferenciales considerar neumonía organizada, neumonia eosinófila, vasculitis. Estas alteraciones pueden corresponder a manifestación de toxicidad a drogas.